Tomografía computada de tórax

Hallazgos:
Árbol traqueo-bronquial principal permeable. No se observan imágenes de condensación. Aumento en número y tamaño de los múltiples nódulos pulmonares conocidos, de distribución al azar, compatible con implantes secundarios. A modo de ejemplo el nódulo del segmento anterior del lóbulo superior izquierdo (imagen 124), actualmente mide 15 mm (previamente medía 12 mm). Atelectasias subsegmentarias lineales bibasales. Opacidad lineal en lóbulo superior izquierdo, que puede corresponder a secuela actínica. No se observa derrame pleural ni pericárdico. Corazón de tamaño normal. Grandes vasos mediastínicos de trayecto y calibre normales. Ateromatosis calcificada aortocoronaria. Múltiples linfonodos hiliares y mediastínicos aumentados de tamaño, el mayor de hasta 15 mm en su eje menor. Linfonodo de 5 mm en la cadena mamaria derecha, de similar tamaño. Lesión nodular retráctil axilar derecha conocida, sin cambios. También permanece estable una imagen con densidad de partes blandas de la pared torácica paraesternal izquierda. Calcificaciones mamarias izquierdas, sin variaciones significativas. Esclerosis de cuerpo vertebral D6, lesión mixta lítica-esclerotica en D10, especialmente en su apófisis transversa izquierda. Progresión del compromiso osteolítico-esclerotico conocido en D12 y L2. No se observan lesiones óseas traumáticas. Clips metálicos en región pectoral derecha.

Impresión:
Control de cáncer de mama, con signos de progresión del compromiso metastásico pulmonar y de la columna vertebral Adenopatías hiliares y mediastínicas, posiblemente de secundarias. Resto de examen sin cambios significativos.